TC de tórax

Hallazgos:
Tráquea y bronquio fuentes permeables. Derrame pleural derecho leve, con densidad de agua. Atelectasia parcial del lóbulo inferior derecho. No se observa focos de condensación ni nódulos pulmonares mayores de 5 mm. Grandes vasos mediastínicos permeables. Dilatación y defectos de llenado hipodensos centrales para ramas de la arteria pulmonar subsegmentarias apicales del lóbulo superior derecho, anteriores del lóbulo superior derecho, segmentaria medial del lóbulo medio y en la rama para el lóbulo inferior derecho compatible con trombos, así como en ramas subsegmentarias anteriores del lóbulo superior izquierdo, rama lingular y rama lobar inferior izquierda. El tronco arterial pulmonar mide 31 mm, sus ramas principales también están algo dilatadas. Corazón de tamaño normal. Relación VD/VI menor de 1. No se observa derrame pericárdico. Nódulos tiroideos calcificados. Linfonodos paratraqueales inferiores derechos de hasta 15 mm e hiliares izquierdos de hasta 10 mm. Otros linfonodos levemente aumentados de tamaño retrocrurales derechos. Lesión ósea mixta que compromete el cuerpo esternal con destrucción de ambas corticales, pequeño foco esclerótico en el sexto arco costal anterior izquierdo, inespecífico.

Impresión:
Tromboembolismo pulmonar bilateral lobar y segmentario de aspecto agudo, asociado a dilatación de la arteria pulmonar, que pudiera traducir sobrecarga ventricular derecha. Leve derrame pleural derecho. Adenopatías mediastínicas derechas e hiliares izquierdas. Lesión ósea mixta de aspecto agresivo esternal.